Descripción de hallazgos: Árbol traqueo bronquial principal permeable. Disminución de volumen del pulmón derecho. No se observa focos de condensación. Pequeño nódulo calcificado de 4 mm en lóbulo inferior derecho, benigno. No se observa otros nódulos. No se observa derrame pleural. Leve engrosamiento pleural retráctil en el lóbulo superior derecho de aspecto residual. Algunas atelectasias subsegmentarias bibasales. Corazón de tamaño normal. Pericardio sin alteraciones. Calcificaciones coronarias. Grandes vasos mediastínicos de trayecto y calibre conservado. Ateromatosis aórtica y de troncos supraaórticos. Linfonodos mediastínicos de tamaño normal. Esqueleto torácico sin lesiones traumáticas ni destructivas. Nódulo hipodenso tiroideo derecho de 15 mm.
Impresión: Examen sin evidencia de diseminación de primario conocido. Ateromatosis aortocoronaria y de troncos supraaórticos. Nódulo tiroideo derecho.